Hallazgos:
Se cuenta con tomografía computada de tórax del 09.02.2010 para comparar. Arbol traqueo bronquial permeable. Con respecto a examen previo se observa que las condensaciones bibasales han disminuido de tamaño significativamente, sin evidenciarse nuevos focos de compromiso parenquimatoso. Silueta cardíaca dentro de límites normales. No se observan linfonodos mediastínicos mayores a 10 mm. Aorta de trayecto y calibre habitual.

Impresión:
Regresión parcial de focos de condensación bibasales con respecto a examen previo.